INFORME DE TC DE TÓRAX
HALLAZGOS: Al comparar con estudio anterior ha disminuido significativamente el derrame pleural. Actualmente se observan burbujas de gas en su interior y loculación. El tubo de drenaje pleural se observa con extremo en la cisura mayor, en relación parcial con el derrame. Engrosamientos nodulares de la pleura. Masa en el lóbulo medio sin cambios. Nódulo adyacente al bronquio intermediario. Nódulo del lóbulo superior izquierdo sin variaciones. Grandes vasos y corazón sin cambios. Adenopatías en la cadena mamaria derecha.
IMPRESIÓN DIAGNÓSTICA: Disminución del derrame pleural al comparar con estudio anterior. Neumotórax derecho tabicado. Masa del lóbulo medio y nódulo pulmonar izquierdo sin cambios.